Hallazgos: Vía aérea principal permeable, sin imágenes endoluminales, persisten sin cambios significativos opacidades retractiles en vidrio esmerilado en el aspecto medial de ambos apices, de aspecto residual. No se observan focos de condensación ni nódulos de aspecto sospechoso. En el segmento posterior del lóbulo superior derecho persiste una imagen quística bilobulada de 8 mm con paredes levemente engrosado, que no ha variado significativamente. Nódulos para cisural de aspecto benigno a derecha, de 3 mm sin cambios (imagen 69). Superficies pleural y pericárdica sin alteraciones. No se observa neumotórax. Grandes vasos mediastínicos de trayecto y calibre normales. Placas de ateromas calcificados en el arco aórtico. Corazón de tamaño normal. No se observan linfonodos mediastínicos ni hiliares aumentados de tamaño. Linfonodos calcificados adyacente a los vasos supra aórticos a izquierda, sin cambios. Esqueleto óseo sin lesiones destructivas. Cambios degenerativos de vértebras dorsales medias. No se observa la glándula tiroides.
Impresión diagnóstica: Opacidades pulmonares apicales de aspecto cicatricial residual, sin cambios. Quiste de paredes levemente engrosadas y pequeño nódulo cisural benigno en campo pulmonar derecho, ambos estables.